Tomografía computada de tórax
Hallazgos: Adecuada representación del tronco y las ramas de la arteria pulmonar con la inyección de contraste. Moderado artefacto de movimiento. No se observa defectos de llene a nivel segmentario. Tronco de la arteria pulmonar de calibre normal. Relación VD - VI menor a 1. Extensa condensación con broncograma mucoso y angiograma de ambos lóbulos inferiores en sus segmentos basales asociado a ocupación por material hipodenso de los bronquios segmentarios respectivos. Árbol tráqueo bronquial principal permeable. No observo lesiones pulmonares cavitadas. Derrame pleural bilateral de leve cuantía. En el mediastino la aorta y arteria pulmonar presenta calibre, no hay adenopatías. Los cortes que incluyen abdomen muestran discreto neumoperitoneo y hepatomegalia.
Impresión diagnóstica: Sin evidencias de tromboembolismo pulmonar. Leve neumoperitoneo, hepatomegalia. Extenso focos de condensación de ambos lóbulos inferiores.